Informe de TC de tórax

Hallazgos:
Árbol traqueo-bronquial principal permeable. Bronquiectasias cilíndricas y varicosas del lóbulo medio, sin cambios. Impactaciones mucosas de la vía aérea distal. Han disminuido las imágenes de relleno alveolar distal, los nódulos centrolobulillares y los tapones mucosos del lóbulo medio, se mantienen las densidades centrolobulillares en segmento basal medial del lóbulo inferior derecho y basal posterior del lóbulo inferior izquierdo pero han aparecido otras densidades similares y de relleno alveolar en los segmentos superior y basal lateral y posterior del lóbulo inferior derecho y superior del lóbulo inferior izquierdo. Persiste la atelectasia parcial del lóbulo medio. Trazas de enfisema centrolobulillar bilateral, sin cambios. No se observa derrame pleural. Corazón de tamaño normal. Pericardio sin alteraciones. Calcificaciones en arterias coronarias. Grandes vasos mediastínicos de calibre conservado. No se observa adenopatías mediastínicas. Sin evidencias de lesiones óseas traumáticas ni destructivas.

Impresión:
Disminución de los signos de bronquiolitis infecciosa del lóbulo medio y aparición de nuevos focos inflamatorios en los lóbulos inferiores. Bronquiectasias del lóbulo medio. Ateromatosis coronaria.